Hallazgos:
Vía aérea principal permeable. Ascenso del hemidiafragma derecho. No se observan imágenes de condensación. Pequeños nódulos pulmonares bilaterales menores de 4 mm. No se observa derrame pleural. Tronco de la arteria pulmonar mide hasta 30 mm. Aorta torácica de calibre normal, con algunas placas de ateroma parcialmente calcificadas parietales y en troncos supraaórticos. Corazón de tamaño normal. Linfonodos paracardiacos derechos de hasta 6 mm. Pequeña hernia hiatal por deslizamiento.

Impresión:
Pequeños nódulos pulmonares bilaterales de naturaleza indeterminada. Ateromatosis cálcica aórtica y de troncos supraaórticos. Leve aumento de calibre del tronco de la arteria pulmonar. Linfonodos paracardiacos derechos discretamente aumentados de tamaño.